TC de tórax
Hallazgos: Árbol traqueo-bronquial principal permeable. Calcificaciones parietales en vía aérea central y periférica. Leve dilatación bronquial y bronquiolar en los lóbulos inferiores. Bandas pleuroparenquimatosas en segmentos anterior de LSD y lingular inferior. No se observa imágenes de condensación. Nódulo de 4 mm (imagen 50) en segmento apicoposterior de LSI. Discreto engrosamiento septal liso en los lóbulos superiores, inespecífico. Superficies pleurales y pericardio sin alteraciones. Corazón de tamaño normal. Ateromatosis cálcica de vasos coronarios. Grandes vasos mediastínicos de trayecto y calibre normales. Placas cálcicas en aorta descendente. No se observa linfonodos mediastínicos aumentados de tamaño. Esqueleto torácico sin lesiones traumáticas ni infiltrativas. Cambios degenerativos en columna dorsal. Imagen nodular hipodensas hepática en el lóbulo derecho, posiblemente quiste y quistes parapiélicos renales izquierdos.
Impresión: Bronquiectasias en lóbulos inferiores. Pequeño nódulo en LSI, inespecífico. Ateromatosis aorto-coronaria.